Tomografía computada de tórax

Hallazgos:
Arbol traqueo-bronquial permeable. Persisten las bandas densas y los fenómenos de retracción descritos en el examen previo en los lóbulos superiores y lóbulo medio, sin cambios. Dos pequeños nódulos de hasta 2 mm en el segmento superior del lóbulo inferior izquierdo (imagen 75) y en el segmento apical derecho (imagen 42), sin cambios. Disminución de las opacidades en vidrio esmerilado bilaterales descritas previamente. No se observan imágenes de condensación. Superficies pleurales y mediastínicas sin alteraciones. Disminución de calibre de las venas yugular interna y subclavia izquierdas, ya presente en estudio previo. El tronco de la arteria pulmonar mide 24 mm. Ateromatosis cálcica de la aorta y troncos supraaórticos. Reservorio de quimioterapia en tejido subcutáneo de la pared torácica superior izquierda con extremo distal del catéter en el tronco venoso braquiocefálico izquierdo. Corazón de tamaño normal. Calcificaciones coronarias. No se observan linfonodos mediastínicos ni hiliares aumentados de tamaño. Esqueleto torácico sin lesiones de aspecto agresivo. Secuela de fractura en 6° arco costal anterior derecho.

Impresión:
Cambios post actínicos en lóbulos superiores y lóbulo medio, sin variaciones respecto a estudio previo. Signos de trombosis venosa crónica yugular interna y subclavia izquierdas. Ateromatosis aortocoronaria.